Tomografía computada de tórax

Antecedentes:
Control de lesiones cavitadas pulmonares. Se compara con tomografía de hace aproximadamente 7 días.

Hallazgos:
Examen limitado por artefacto de movimiento respiratorio. Vía aérea principal permeable. Tubo traqueal persiste posición baja, insinuado en bronquio fuente derecho. Se mantiene la atelectasia lobar inferior izquierda y actualmente también se aprecia atelectasia casi completa del lóbulo inferior derecho. Persisten los múltiples nódulos pulmonares bilaterales y periféricos, algunos confluentes y varios cavitados, que no han varíado en tamaño pero algunos actualmente presentan mayor cavitación. Se ha agregado significativo mayor compromiso del lóbulo superior derecho, determinado por nuevos focos de condensación peribronquiales y nódulos pulmonares. Leve a moderado derrame pleural bilateral, que ha aumentado respecto a estudio previo. Grandes vasos mediastínicos sin cambios. Cardiomegalia global. Resolución del derrame pericárdico. Adenopatías paratraqueales sin cambios. Persisten los cambios inflamatorios en relación a la articulación glenohumeral derecha y algunas colecciones. Sonda enteral avanzada infradiafragmática.

Impresión:
Persisten los numerosos nódulos y masas pulmonares bilaterales cavitados, de aspecto inflamatorio - infeccioso. En control actual se ha agregado mayor compromiso del lóbulo superior derecho. Aumento del derrame pleural bilateral, actualmente moderado, con atelectasia de lóbulos inferiores. Tubo traqueal en posición baja, insinuado en bronquio fuente derecho. Resto sin cambios.